TC DE TÓRAX

HALLAZGOS:
Árbol traqueo-bronquial principal permeable. Pequeño traqueocele posterolateral derecho. Atelectasias subsegmentarias en segmento lingular y lóbulos inferiores. No se observa imágenes de condensación ni nódulos sospechosos. Superficies pleurales y pericardio sin alteraciones. Imagen densa adyacente al contorno posterior de la superficie pleural posterior derecha, de aspecto atelectásico. Corazón de tamaño normal. Aorta y arteria pulmonar de calibre normal. No se observa adenopatías mediastínicas. Imágenes líticas multisegmentarias mal definidas en cuerpos vertebrales, de aspecto agresivo.

IMPRESIÓN:
Atelectasias subsegmentarias en segmento lingular y lóbulos inferiores. Imagen densa adyacente al contorno posterior de la superficie pleural posterior derecha, de aspecto atelectásico. Imágenes líticas en cuerpos vertebrales, con aspecto de implantes secundarios.